TC DE TÓRAX

HALLAZGOS:
Árbol traqueo-bronquial principal permeable. Imagen de bordes convexos y densidad de partes blandas en el tercio inferior del lumen de la tráquea, que desaparece en segunda inspiración, compatible con contenido mucoso. Pulmones adecuadamente insuflados, sin imágenes de condensación ni nódulos. Banda atelectásica subsegmentaria en segmento posterior del lóbulo superior derecho. No se observa derrame pleural. Corazón de tamaño normal. Pericardio sin alteraciones. Grandes vasos mediastínicos de trayecto y calibre normales. Pequeña burbuja aérea en el aspecto no declive del tercio proximal del tronco de la arteria pulmonar, probablemente proveniente de inyección venosa periférica. No se observan linfonodos mediastínicos aumentados de tamaño. Esqueleto torácico sin lesiones traumáticas ni infiltrativas evidentes.

IMPRESIÓN:
Examen sin evidencias de complicación traumática intratorácica.